Hallazgos:
Árbol traqueo-bronquial principal permeable. Pulmones sin imágenes de condensación. Pequeñas bandas atelectásicas en el lóbulo medio, língula y lóbulo inferior izquierdo. Algunos nódulos pulmonares bilaterales, el mayor de 5 mm en el segmento apicoposterior del lóbulo superior izquierdo. Superficies pleurales y pericardio sin alteraciones. Corazón de tamaño normal. Grandes vasos mediastínicos de trayecto y calibre normales. El tronco de la arteria pulmonar mide 24 mm, la aorta ascendente 31 mm y la aorta descendente 26 mm. No se observan linfonodos mediastínicos aumentados de tamaño. Esqueleto torácico sin lesiones destructivas. Pequeña hernia diafragmática posterior izquierda con contenido adiposo.

Impresión:
Nódulos pulmonares bilaterales de naturaleza indeterminada.